TC de tórax
Descripción de hallazgos: Árbol traqueo-bronquial principal permeable. No se observa imágenes de condensación. Leve disminución de tamaño objetivable del nódulo del segmento anteromedial del lóbulo inferior izquierdo, que en control actual mide 10 mm (imagen 248; previo 11 mm). Los restantes nódulos pulmonares muestran similar tamaño El antiguo nódulo cavitado del segmento lingular superior (imagen 136), en control actual se observa como una imagen cistoídea de 14mm. No han aparecido nuevos nódulos pulmonares sospechosos. Grandes vasos mediastínicos de trayecto normales. No se identifica defectos de llene evidentes en arterias pulmonares y ramas principales. Pericardio sin alteraciones. No se observa derrame pleural. Corazón de tamaño normal. Grandes vasos mediastínicos de trayecto y calibre normales. No se observa linfonodos mediastínicos aumentados de tamaño. Esqueleto torácico sin lesiones traumáticas ni infiltrativas evidentes. Reservorio de quimioterapia en región pectoral derecha con catéter con extremo distal en vena cava superior. Resto del estudio sin cambios relevantes que consignar
Impresión: Estabilidad de tamaño de los nódulos pulmonares sólidos bilaterales que se controlan.